TOMOGRAFÍA COMPUTADA DE TÓRAX
DESCRIPCIÓN DE HALLAZGOS: Vía aérea central permeable. Leve engrosamiento bronquial, trazas de enfisema centroacinar y mínimo paraseptal, sin cambios Engrosamiento septal liso bilateral de aspecto congestivo, más evidente en lóbulo inferior izquierdo, sin variación significativa. Ha aparecido un pequeño foco de vidrio esmerilado en segmento apicoposterior del lóbulo superior izquierdo. No se identifican focos de condensación. Persiste sin cambios la atelectasia de gran parte del lóbulo inferior derecho y parcial del segmento lateral del lóbulo medio, sin cambios. Con el uso de contraste se observa un aparente foco de menor realce en el parénquima pulmonar colapsado lóbulo inferior derecho de aproximadamente 22 x 13 mm. Opacidades nodulares periféricas sólidas y subsólidas de hasta 3 mm en el lóbulo superior derecho de similar tamaño y cuantía. Derrame pleural bilateral, de moderada cuantía a derecha y leve a izquierda, sin signos de loculación y con densidad líquida. Superficies pleurales lisas, sin engrosamiento nodular. Persisten las opacidades en vidrio esmerilado adyacentes al derrame en segmento posterior del lóbulo superior derecho. Corazón de tamaño normal. Pericardio fino, sin derrame. Calcificaciones coronarias. Grandes vasos mediastínicos de trayecto y calibre normal. Ateromatosis mixta aortica y de vasos supraaórticos. Adenopatías paratraqueales inferiores e hiliar izquierdas de hasta 12 mm. Espondilosis dorsal y secuela de fractura de clavícula derecha. No se observan lesiones óseas de aspecto agresivo. Nódulo suprarrenal derecho ya conocido como adenoma, sin cambios.
IMPRESIÓN: Similares signos de congestión pulmonar. Derrame pleural bilateral, de mayor cuantía a derecha donde es moderado y asocia atelectasia lobar inferior y parcial del lóbulo medio. Foco de menor captación del contraste en parénquima colapsado del lóbulo inferior izquierdo, no caracterizable. De estimarse necesario pudiera ser revaluado una vez resuelto el compromiso atelectásico. Opacidades nodulares del lóbulo superior derecho, sin cambios. Adenopatías paratraqueales inferiores e hiliar izquierdas. Resto sin nuevos hallazgos.